Informe de TC de tórax
Descripción de hallazgos: Vía aérea central permeable, con algunas secreciones en el lumen de la tráquea. Extenso foco de relleno alveolar en el lóbulo superior derecho, mal delimitado, que compromete principalmente los segmentos apical y posterior, que presenta varias cavitaciones, la mayor de 31 mm, que impresiona comunicada con la vía aérea. Se asocia a numerosos nódulos pulmonares centrolobulillares y focos de relleno alveolar nodulares en todo el pulmón derecho y en el lóbulo superior izquierdo, la mayoría con distribución en árbol en brote y algunos cavitados. No se observa derrame pleural. Grandes vasos mediastínicos permeables y de calibre conservado. Dilatación de arterias bronquiales hasta 3 mm. Corazón de tamaño normal. No se observa derrame pericárdico Algunos linfonodos mediastínicos e hiliares derechos hasta 9 mm. . Esqueleto torácico sin lesiones destructivas.
Impresión diagnóstica: Los hallazgos descritos sugieren como primer diagnóstico posible TBC pulmonar. Leve dilatación de arterias bronquiales.